Tomografía computada de tórax
Hallazgos: Vía aérea principal permeable. No se observa focos de condensación ni nódulos sospechosos. Atelectasias segmentarias basales bilaterales. Vena del segmento apicoposterior de lóbulo superior izquierdo, drenando en la vena innominada, ya visualizada en exámenes previos. Restantes vasos mediastínicos de calibre y trayecto conservado. Superficies pleurales sin alteraciones. Corazón de tamaño normal. Pericardio sin alteraciones. No se observa linfonodos mediastínicos aumentados de tamaño. Adenopatías axilares de similar tamaño, ahora presentan aumento de la densidad del tejido adiposo circundante. Signos de edema del tejido celular subcutáneo de la pared torácica. Colección líquida mide aproximadamente 35 x 14 mm en el plano adiposo subcutáneo superficial de la región axilar izquierda. Esqueleto torácico sin lesiones traumáticas ni infiltrativas. Catéter venoso central yugular izquierdo con extremo distal en vena cava superior. Lesión exofítica del plano dermo-epidérmico de la región dorsolumbar derecha, de 13 mm, presente examen previo.
Impresión: Adenopatías axilares bilaterales, con algunos cambios inflamatorios del tejido adiposo circundante. Pequeña colección líquida subcutánea axilar izquierda. Resolución de la condensación basal izquierda. Atelectasias bibasales. Resto sin cambios significativos.